Tomografía computada de tórax
Hallazgos: Examen técnicamente adecuado, con buena opacificación de la arteria pulmonar y sus ramas. No se observan defectos de llene en el árbol arterial pulmonar compatibles con trombos. El Tronco de la arteria pulmonar mide 24 mm de diámetro. Ateromatosis aórtica marginal. Corazón de tamaño normal, con adecuada relación VD/VI. Discreto reflujo de medio de contraste a vena cava inferior. Grandes vasos mediastínicos sin alteraciones. No se observan linfonodos mediastínicos aumentados de tamaño. Superficies pleurales y pericardio sin alteraciones. Árbol traqueo-bronquial principal permeable. El pulmón presenta algunas imágenes en vidrio esmerilado en el segmento posterior del lóbulo inferior derecho que pueden estar en contexto de hipoventilación. Nódulo sólido de 7 mm en el segmento basal del lóbulo inferior derecho (imagen 250). Atelectasias subsegmentarias de ambos lóbulos inferiores y medio, con focos de relleno alveolar asociados. Esqueleto torácico sin lesiones traumáticas ni infiltrativas evidentes. Fenómenos degenerativas de vertebras dorsales bajos. Se observan dos imágenes quísticas, no caracterizables, del polo superior del riñón derecho.
Impresión: Examen sin evidencias de tromboembolismo pulmonar. Nódulo pulmonar inferior derecho, pequeños focos de relleno alveolar inespecíficos y banda atelectásicas basales. Se sugiere controlar. Ateromatosis aórtica. Quistes renales derechos, no caracterizables por este estudio.